Tomografía computada de tórax
Descripción de hallazgos: Adecuado contraste de la arteria pulmonar y sus ramas, no se identifica defectos de llene sugerentes de trombos. Tronco arterial pulmonar de calibre normal. Corazón de tamaño normal, no se observa derrame pericárdico. Aorta permeable, con calcificaciones parietales, presenta dilatación del istmo, de 35 mm. Pequeña hernia hiatal por deslizamiento. No se observaron adenopatías. Vía aérea principal permeable, de paredes algo engrosadas. No se observa condensaciones Engrosamiento pleural no calcificado en la superficie diafragmática del lóbulo inferior derecho, con un espesor máximo aproximado de 9 mm, asociada a una imagen compatible con atelectasia redonda en el segmento basal anterior del lóbulo inferior derecho. Otro engrosamiento pleural nodular en el lóbulo medio, de 10 mm. Ambas imágenes no presentan cambios respecto de tomografía de 2016. Esqueleto torácico sin lesiones de carácter agresivo.
Impresión: Engrosamiento pleural basal derecho, sin cambios. Hernia hiatal. Leve dilatación del istmo aórtico.